Hallazgos:
Árbol tráqueo-bronquial principal permeable. Bronquiolectasia aislada en el segmento anterior del lóbulo superior izquierdo. No se observa focos de condensación ni nódulos pulmonares mayores a 3 mm. Superficies pleurales sin alteraciones. Corazón de tamaño aumentado, por dilatación de las cavidades derechas. Prótesis valvular mitral. Calcificaciones en arterias coronarias. No se observa derrame pericárdico. Tronco de la arteria pulmonar mide 30 mm. Placas parietales aórticas calcificadas sin variación. No se observa linfonodos mediastínicos mayores a 10 mm. Esqueleto torácico sin lesiones de aspecto agresivo. Suturas de esternotomía continuas. Finos electrodos epicárdicos.

Impresión diagnóstica:
Examen sin hallazgos sugerentes de diseminación en el tórax. Dilatación de cámaras cardíacas derechas. Ateromatosis aortocoronaria.